Tomografía computada de tórax

Descripción de hallazgos:
Árbol tráqueo-bronquial principal permeable. Grandes vasos mediastínicos de trayecto y calibre normal. Como variante anatómica, origen de carótida común izquierda desde el tronco braquiocefálico derecho. Pulmones bien insuflados, sin sombras de condensación. En el parénquima pulmonar se observan al menos 17 pequeños nódulos no mayores de 4 mm No se observa derrame pleural. No se observa linfonodos mediastínicos aumentados de tamaño. Corazón de tamaño normal.

Impresión:
Pequeños nódulos pulmonares de naturaleza indeterminada